INFORME DE TC DE TÓRAX
HALLAZGOS: Vía aérea central permeable. Pequeño traqueocele posterolateral derecho. No se identifica condensaciones ni nódulos pulmonares sospechosos. Pequeños nódulos bilaterales de 2 mm. Atelectasias subsegmentarias en língula y en lóbulo medio. Superficies pleurales lisas. Corazón de tamaño conservado. Pericardio sin alteraciones. Aorta ascendente aumentada de calibre, mide hasta 43 mm. La aorta descendente de calibre normal, mide 25 mm. Algunas placas de ateroma calcificadas en el arco aórtico. Tronco de la arteria pulmones mide 21 mm. No se aprecian linfonodos mediastínicos aumentados de tamaño. Esteatosis hepática difusa.
IMPRESIÓN DIAGNÓSTICA: Dilatación de la aorta ascendente. Esteatosis hepática difusa.